Descripción de hallazgos: Tráquea y bronquios permeables y de calibre normal. Alteraciones cicatriciales en ambos ápices pulmonares. No se observan focos de consolidación ni nódulos. Grandes vasos de configuración normal. La aorta ascendente mide 31 mm., la descendente 23 mm. La arteria pulmonar principal mide 23 mm. Linfonodos mediastínicos de tamaño normal. Adenopatías infra claviculares, axilares y cervicales bajas derechas. Leve espondilosis dorsal.
Impresión diagnóstica: Adenopatías axilares supra claviculares y cervicales bajas derechas. Alteraciones cicatriciales de los ápices pulmonares.